Informe de TC de tórax
Descripción de hallazgos: Artefacto por movimiento respiratorio, mayor en las bases, que disminuye la calidad de imagen. Vía aérea principal permeable. Leve dilatación bronquial cilíndrica en el lóbulo inferior izquierdo. Focos de vidrio esmerilado periféricos en el lóbulo superior derecho y en el segmento apicoposterior del lóbulo superior izquierdo. Algunas imágenes parenquimatosas en banda, asociadas a bronquiolectasias por tracción en la base pulmonar izquierda. Nódulos sólidos de 12 mm en el segmento basal lateral del lóbulo inferior izquierdo, que previamente medía 8 mm. Imágenes quísticas aéreas en la base izquierda, que no han variado significativamente. Leve enfisema pulmonar paraseptal. Derrame pleural laminar bilateral. Grandes vasos mediastínicos de calibre conservado. Placas de ateroma parietales aórticas y en troncos supraaórticos. Corazón de tamaño normal. Calcificaciones coronarias. No se observa derrame pericárdico. Hernia hiatal por deslizamiento. No se identificaron linfonodos mayores de 10 mm. Sin lesiones óseas de carácter agresivo.
Impresión: Focos de vidrio esmerilado en los lóbulos superiores, que puede ser de origen inflamatorio. Nódulo pulmonar basal izquierdo de mayor tamaño que en examen previo. Algunos cambios fibróticos pulmonares basales izquierdos. Bronquiectasias del lóbulo inferior izquierdo. Ateromatosis aortocoronaria y de troncos supraaórticos. Hernia hiatal. Derrame pleural laminar bilateral. Enfisema pulmonar.